Tomografía computada de tórax

Hallazgos:
Examen técnicamente adecuado, con buena opacificación de la arteria pulmonar y sus ramas, aunque limitado por artefacto por movimiento. No se observa defectos de llene en el árbol arterial pulmonar que sugieran trombos. Tronco de la arteria pulmonar de 15 mm de diámetro. Cámaras cardiacas de tamaño conservado, con relación VD/VI < 1. Tráquea y bronquios fuente permeables. Extenso compromiso neoplásico pulmonar derecho, hiliar bilateral, pleural, pericárdico y mediastínico, que engloba los grandes vasos, principalmente el tronco de la arteria pulmonar y sus principales ramas, las que presentan un menor calibre, aunque permeables. Similar compromiso compresivo se identifica en las ramas bronquiales principales para todos los lóbulos pulmonares. Oclusión de la vena pulmonar superior derecha y prácticamente completa de la vena cava superior, con desarrollo de extensa circulación colateral en la pared torácica. Aorta torácica de calibre normal, con ateromatosis aortocoronaria y de troncos supraaórticos. Engrosamiento intersticial perihiliar derecho adyacente al compromiso neoplásico descrito, sugerente de linfangitis carcinomatosa. Moderado enfisema pulmonar, de predominio en lóbulos superiores. Derrame pleural bilateral, de moderada cuantía a derecha y leve a izquierda. No se observa derrame pericárdico. Esqueleto torácico sin lesiones infiltrativas evidentes. Fractura por aplastamiento de T9, sin compromiso evidente de muro posterior, posiblemente por insuficiencia.

Impresión:
Examen sin evidencias de tromboembolismo pulmonar. Extenso compromiso neoplásico pulmonar derecho, hiliar bilateral y mediastínico, con compresión/oclusión de estructuras vasculares y bronquiales principales, asociado a signos de linfangitis carcinomatosa según lo descrito. Enfisema pulmonar. Derrame pleural bilateral, de moderada cuantía a derecha y leve a izquierda. Ateromatosis aortocoronaria y de troncos supraaórticos. Fractura por aplastamiento de T9, posiblemente por insuficiencia.